Tomografía computada de tórax
Descripción de hallazgos: Adecuada opacificación del tronco de la arteria pulmonar, sus ramas principales y segmentarias. No se observan defectos de lleno que sugieran trombos. Tronco de la arteria pulmonar de calibre normal. Restantes grandes vasos del mediastino de calibre conservado, permeables. Ateromatosis aórtica. Calcificaciones valvulares aórticas. Corazón de tamaño normal. Relación VD / VI menor de 1. No se observan adenopatías mediastínicas. Dilatación esofágica difusa, posiblemente en contexto de su patología de base Moderado derrame pleural bilateral. No se identifican focos de condensación ni nódulos sospechosos. Vía aérea principal permeable. Fractura antigua del arco posterior de las costillas 8ª y 9ª a izquierda.
Impresión diagnóstica: Examen sin evidencias de tromboembolismo pulmonar. Moderado derrame pleural bilateral. Ateromatosis aórtica.